Descripción de hallazgos:
Traquea y bronquios permeables, de calibre normal. Leves cambios cicatriciales en las regiones apicales de ambos lóbulos superiores. Bulas apicales bilaterales, la mayor de ellas ubicada en el ápice derecho de 2,6 cm. Foco de aumento de densidad en vidrio esmerilado en el segmento apical del lóbulo superior derecho, que contacta con la periferia del pulmón, compatible con un sangramiento pulmonar a este nivel. No se observan nódulos ni masas pulmonares. Superficies pleurales normales. Grandes vasos de trayecto y calibre conservado. Corazón de tamaño normal. Arterias bronquiales de calibre conservado. No se observan arterias sistémicas aumentadas de calibre en la pared torácica. Linfonodos mediastínicos de tamaño normal.

Impresión:
Leves cambios cicatriciales en los ápices pulmonares. Bulas apicales. Hemorragia pulmonar en el segmento apical del lóbulo superior derecho.